Tomografía computada de tórax
Hallazgos: Traquea y bronquios principales permeables, de calibre conservado. Grandes vasos mediastínicos de trayecto y calibre normal. No se observan linfonodos mediastínicos, hiliares ni parietales aumentados de tamaño. Bandas atelectasicas bibasales, algunas de ellas con broncograma y asociadas a pequeños focos de condensación periféricos que ceden parcialmente en prono. No se observan nódulos pulmonares mayores de 3 mm. Corazón de tamaño normal. Pericardio sin alteraciones. No se observa derrame pleural. Esqueleto torácico sin lesiones. Incidentalmente se identifican lesiones focales hepáticas hipodensas, de aspecto quistico de hasta 7 mm.
Impresión: Bandas atelectásicas bibasales.